TOMOGRAFÍA COMPUTADA DE TÓRAX

HALLAZGOS:
Aorta torácica de calibre y trayecto conservados en todos sus segmentos. No se observa flaps de disección, hematoma intramural ni ulceras penetrantes. Válvula aórtica tricúspide, con velos finos. A nivel de la aorta ascendente, se identifican múltiples imágenes hipodensas endoluminales libres , el de mayor tamaño de hasta 12 mm, algunas de ellas impresionan en contacto con la pared. Tronco de la arteria pulmonar de 25 mm de diámetro. No se observa defectos de llene central en ramas principales compatibles con trombos. Corazón levemente aumentado de tamaño, a expensas de las cámaras cardiacas derechas. No se identifican trombos intracavitarios. Pericardio fino. Leve Ateromatosis aórtica. No se observa linfonodos mediastínicos aumentados de tamaño Superficies pleurales sin alteraciones, sin derrame. Árbol traqueo-bronquial principal permeable. Algunas secreciones a nivel de la tráquea. Pulmones hipoinsuflados, no se observa imágenes de condensación ni nódulos de aspecto sospechoso. Hernia hiatal.

IMPRESIÓN:
Imágenes hipodensas endoluminales a nivel de la aorta ascendente, que podrían corresponder a trombos o a una lesión de aspecto tumoral . Leve cardiomegalia a expensas de cámaras derechas. Hernia hiatal.